TC DE TÓRAX

DESCRIPCIÓN DE HALLAZGOS:
Árbol tráqueo-bronquial principal permeable. No se observa focos de condensación. Enfisema centrolobulillar y paraseptal de predominio en lóbulos superiores. Dos nódulos de 3 mm en segmento apicoposterior del lóbulo superior izquierdo y en segmento basal lateral del lóbulo inferior izquierdo, sin cambios. No se observa derrame pleural. No se observa linfonodos mediastínicos aumentados de tamaño. Corazón de tamaño normal. Grandes vasos mediastínicos de calibre normal, con algunas placas de ateroma calcificadas parietales aórticas. Reservorio de quimioterapia con catéter venoso subclavio izquierdo con extremo en vena cava superior.

IMPRESIÓN DIAGNÓSTICA:
Pequeños nódulos pulmonares izquierdos, sin cambios con respecto a examen previo. Enfisema pulmonar. Ateromatosis cálcica aórtica.